Informe de TC de tórax

Descripción de hallazgos:
Examen técnicamente adecuado, con buena opacificación de la arteria pulmonar y sus ramas. No se observa defectos de llene en el árbol arterial pulmonar compatibles con trombos. Tronco de la arteria pulmonar de calibre normal, mide 28 mm de diámetro. Cámaras cardiacas de tamaño conservado, con relación VD/VI < 1. Restantes vasos mediastínicos sin alteraciones. No se observa linfonodos mediastínicos aumentados de tamaño. Superficies pleurales y pericardio sin alteraciones. Vía aérea principal permeable. Atelectasias subsegmentarias bibasales. No se observa focos de condensación ni nódulos pulmonares mayores de 5 mm. Esqueleto torácico sin lesiones.

Impresión:
Examen sin evidencia de tromboembolismo pulmonar.